DESCRIPCIÓN DE HALLAZGOS:
Los pequeños nódulos pulmonares visualizados en estudio previo del 30 de julio de 2010 no presentan cambios en morfología ni tamaño. No han aparecido otros nódulos pulmonares. No se observan focos de condensación. Grandes vasos de configuración y calibre conservado. Ateromatosis aórtica. Corazón de tamaño normal. No se observan linfonodos hiliares o mediastínicos aumentados de tamaño. Glándulas suprarrenales normales.

IMPRESIÓN:
Pequeños nódulos pulmonares sin cambios al comparar con estudio anterior.